HALLAZGOS:
Árbol traqueo bronquial principal permeable. No se observa focos de condensación. Nódulo en vidrio esmerilado de 4 mm en segmento apical del lóbulo superior derecho (imagen 75, serie 1). Nódulos de hasta 2 mm en el segmento lateral del lóbulo medio (imagen 140, serie 1), y en el segmento basal lateral del lóbulo inferior derecho (imagen 148, serie 1). Nódulo de 2 mm en el segmento basal posterior del lóbulo inferior izquierdo (imagen 226, serie 1). Los nódulos descritos no han variado y no se observan otros nódulos. Superficies pleurales y pericardio sin alteraciones. Corazón de tamaño normal. Grandes vasos mediastínicos de trayecto y calibre conservados. No se observa linfonodos mediastínicos aumentados de tamaño. Esqueleto torácico sin lesiones traumáticas ni infiltrativas evidentes. pectus carinatum. Se observa un nódulo mamario derecho de 7 mm (imagen 164, serie 1), sin cambios. Glándula tiroides de aspecto heterogéneo, con algunos focos hipodensos en ambos lóbulos.

IMPRESIÓN DIAGNÓSTICA:
Nódulos pulmonares estables. No se han agregado nuevos nódulos.